TC de tórax

Descripción de hallazgos:
Enfermedad pulmonar difusa bilateral, caracterizada por densidades reticulares intralobulillares asociadas a bronquiolectasias por tracción y distorsión de la arquitectura pulmonar, lo que indica fibrosis. Estas imágenes comprometen prácticamente la totalidad del pulmón derecho y el lóbulo inferior izquierdo. En el lóbulo superior izquierdo se observa zonas de opacidad en vidrio esmerilado, con conservación de la arquitectura pulmonar y algunos septos engrosados. No se observa focos de condensación. Derrame pleural derecho de leve cuantía. Algunas imágenes de enfisema aisladas. El tronco de la arteria pulmonar se observa discretamente aumentado de calibre. Placas calcificadas en las paredes aórticas. Abundantes calcificaciones en arterias coronarias. Aumento de tamaño de las cámaras cardíacas, particularmente la aurícula derecha. Calcificaciones miocárdicas en el ápex del ventrículo izquierdo. Suturas metálicas esternales. Ganglios mediastínicos aumentados de tamaño en compartimento medio y prevascular. Cirugía de revascularización miocárdica. Nódulo de 6 mm en el segmento ápico posterior del lóbulo superior izquierdo.

Impresión:
Enfermedad pulmonar difusa bilateral, con elementos de fibrosis. Por las características de su distribución y la ausencia de panalización este patrón no es típico de UIP. El componente de vidrio esmerilado y septos engrosados en áreas sin distorsión de la arquitectura pulmonar puede corresponder a edema cardiogénico asociado. Otra posibilidad es una fase acelerada de la enfermedad intersticial difusa. Cardiomegalia con calcificaciones miocárdicas, secuelas de infarto antiguo